HALLAZGOS:
Vía aérea central permeable. Presencia de secresión mucosa en la tráquea. No han aparecido focos de condensación ni nódulos sospechosos. Moderado derrame pericárdico, actualmente con un espesor máximo de 22 mm Derrame pleural izquierdo de discreto mayor cuantía y laminar a derecha. Sin cambios significativos nuevos opacidades parenquimatosas en banda de aspecto atelectásico y discreto engrosamiento liso de los septos adyacentes.No se identifica engrosamiento pleural evidente . Corazón de tamaño normal. Grandes vasos mediastínicos trayecto calibre conservado. No identifico adenopatías mediastínicas. Ha aparecido discreto edema del tejido graso mediastínico, el cual, se encuentra comunicado con el edema del tejido graso cervical inferior izquierdo. Esqueleto torácico sin lesiones agresivas evidentes. Tambien se observa leve aumento de la densidad del tejido adiposo retroperotoneal

IMPRESIÓN DIAGNÓSTICA:
Derrame pericárdico, de mayor cuantía. Derrame pleural bilateral. Aumento de la densidad del tejido graso mediastínico y retroperitoneal. Se sugiere descartar posible síndrome linfoproliferativo